Informe de TC de tórax
Hallazgos: Examen técnicamente adecuado, con buena opacificación de la arteria pulmonar y sus ramas. No se observan defectos de llene en el árbol arterial pulmonar compatibles con trombos. Tronco de la arteria pulmonar de 31 mm de diámetro. Cámaras cardiacas de tamaño conservado, con relación VD/VI < 1. Grandes vasos mediastínicos sin alteraciones. No se observan linfonodos mediastínicos aumentados de tamaño. Superficies pleurales y pericardio sin alteraciones. Árbol traqueo-bronquial principal permeable. Extensas opacidades en vidrio esmerilado en ambos campos pulmonares, con respeto subpleural. Nódulo cavitado de 9 mm en el segmento apicoposterior del LSI. No se identifican imágenes de condensación ni nódulos de carácter sospechoso. Bandas atelectásicas subsegmentarias en ambas bases pulmonares. Esqueleto torácico sin lesiones traumáticas ni infiltrativas evidentes.
Impresión: Examen sin evidencias de tromboembolismo pulmonar. Extensas opacidades en vidrio esmerilado en ambos campos pulmonares, considerar carácter inflamatorio-Infeccioso, parce menos probable hemorragia alveolar.